Informe de TC de tórax

Descripción de hallazgos:
Vía aérea principal permeable. No se identifican focos de condensación. Opacidad parenquimatosa en cuña, de base pleural, en segmento basal posterior del lóbulo inferior izquierdo, de aproximadamente 14 mm, con centro hipodenso, probablemente secuela de infarto pulmonar o neumonía necrotizante, correlacionar con antecedentes y eventualmente controlar. Nódulo de 2 mm en el segmento posterior del lóbulo superior derecho, inespecífico (imagen 94). Nódulo sólido de 7 mm en el segmento superior del lóbulo inferior derecho, inespecífico (imagen 85). Nódulo de 6 mm en el segmento basal lateral del lóbulo inferior izquierdo, inespecífico (imagen 95). No se identifica derrame ni engrosamientos pleurales. Corazón de tamaño normal. Grandes vasos del mediastino permeables y de calibre normal. Ateromatosis aórtica. No se identifican adenopatías mediastínicas. Espondilosis y discopatías degenerativas multisegmentarias. No se identifican lesiones óseas destructivas.

Impresión:
Lesión periférica del lóbulo inferior izquierdo, posiblemente residual. Nódulos pulmonares bilaterales de naturaleza indeterminada.